TOMOGRAFÍA COMPUTADA DE TÓRAX
HALLAZGOS: Traquea y bronquios permeables, de calibre conservado. Banda cicatricial en el lóbulo superior derecho, con aspecto de secuela actínica. Extensa condensación y aumento de atenuación en vidrio esmerilado en el lóbulo inferior izquierdo que compromete prácticamente todos los segmentos basales. Leve derrame pleural izquierdo. En el territorio vascular pulmonar no se observan defectos de llene que sugieran tromboembolismo. No se identifican malformaciones arterio-venosas. Aorta torácica de trayecto y calibre conservado. Dilatación de arterias bronquiales, de mayor calibre en el lado izquierdo, en particular en el lóbulo inferior, donde se observan hasta la periferia pulmonar. No se identifican engrosamientos pleurales o vasos colaterales en la pared torácica o superficie diafragmática. Circulación venosa colateral superior, probablemente secundaria a algún grado de trombosis venosa crónica. No se observan lesiones óseas destructivas. Mastectomía derecha. Prótesis mamaria sin signos de complicación.
IMPRESIÓN: Extensa condensación y aumento de atenuación en vidrio esmerilado en el lóbulo inferior izquierdo sospechoso de hemorragia pulmonar. Leve derrame pleural izquierdo. Dilatación de arterias bronquiales. Signos de trombosis venosa crónica en el tronco braquiocefálico izquierdo. Secuela actínica en el lóbulo superior derecho.